Informe de TC de tórax
Descripción de hallazgos: Tráquea y bronquios permeables, de calibre normal. Quistes de aspecto enfisematoso. Signos de enfermedad pulmonar intersticial fibrosa caracterizada por opacidades reticulares, bronquiectasias por tracción y escasa panalización, con predominio inferior. En el segmento posterior del lóbulo superior derecho se observa un foco de ocupación del espacio aéreo de morfología irregular, que mide 2,2 x 2 cm, con broncograma aéreo en su interior y que se asocia a leves imágenes de ocupación del parénquima en la periferia. Sus contornos son irregulares sin nodularidad definida. También se observa leve condensación basal lateral derecha. No se observa derrame pleural. Grandes vasos de trayecto y calibre conservado. Ateroesclerosis aórtica. Corazón aumentado de tamaño. Linfonodos mediastínicos levemente aumentados de tamaño. No se observan lesiones óseas. Glándulas suprarrenales normales.
Impresión: Signos de enfermedad pulmonar intersticial fibrosa con patrón de posible UIP. Focos de ocupación del espacio en el lóbulo superior derecho persistentes que no estaban presentes en examen del año 2009. Si bien pueden corresponder a lesiones inflamatorias en el diagnóstico diferencial cabe señalar una neoplasia pulmonar. Se sugiere control precoz o bien estudio histológico.